Descripción de hallazgos:
Vía aérea principal permeable, con secreciones abundantes en el lumen de la tráquea. Atelectasia parcial de los lóbulos inferiores. Moderado derrame pleural bilateral, mayor derecha. Algunas opacidades nodulares de relleno alveolar periféricas en los lóbulos superiores, lóbulo medio y segmento superior del lóbulo inferior derecho. Leve engrosamiento septal liso. Imágenes aisladas en el enfisema centrolobulillar. Grandes vasos mediastínicos permeables. Calcificaciones parietales aórticas. Leve dilatación de arterias bronquiales hasta 2,3 mm. Corazón de tamaño normal. Calcificaciones en arterias coronarias. Leve derrame pericárdico. Numerosas adenopatías cervicales inferiores bilaterales, mediastínicas prevasculares, paratraqueales superiores e inferiores, subaórticas, subcarinales, hiliares y axilares bilaterales, destacando un conglomerado adenopático paratraqueal izquierdo de aproximadamente 6,4 x 6,6 cm, que desplaza la tráquea hacia la derecha y una masa axilar izquierda con densidad líquido de 11 cm, posiblemente adenopatía necrótica. Esqueleto torácico sin lesiones infiltrativas. Pequeñas imágenes hipodensas en el cuerpo esternal, de aspecto no agresivo.

Impresión:
Adenopatías mediastínicas, hiliares, axilares y cervicales inferiores bilaterales, según lo descrito, concordante con diagnóstico de referencia. Derrame pleural bilateral moderado. Opacidades nodulares de relleno alveolar, que pueden estar en contexto de un cuadro inflamatorio - infeccioso. Ateromatosis aortocoronaria.